Informe de TC de tórax
Descripción de hallazgos: Vía aérea principal permeable. Derrame pleural derecho moderado, con densidad de agua, que determina atelectasia completa del lóbulo inferior derecho y de parte del lóbulo superior. Leve derrame pleural izquierdo, con atelectasias en banda basales izquierdas. No se observa neumotórax. Grandes vasos mediastínicos de calibre conservado. Calcificaciones parietales aórticas. Corazón de tamaño normal. No se observa derrame pericárdico. Algunos linfonodos mediastínicos menores 10 mm. Esqueleto torácico sin lesiones destructivas o traumáticas.
Impresión: Derrame pleural derecho moderado y leve a izquierda. Atelectasia del lóbulo inferior derecho. Ateromatosis aórtica.